Informe de TC de tórax

Hallazgos:
Aorta torácica permeable, Las medidas de los diferentes segmentos son: Segmento Medida (mm) Anillo valvular 28 Sinusal 39 Unión sinotubular 30 Ascendente 31 Arco 25 Descendente 23 Hay una calcificación de 19 x 4 mm que se extiende desde la comisura entre los velos aorticos izquierdo y no coronario hasta el aspecto más craneal del anillo mitral. Como variante anatómica se identifica origen alto (tubular) del tronco coronario izquierdo. Tronco de arteria pulmonar y sus ramas son permeables, sin defectos de llene sugerentes de trombosis. El tronco de la arteria pulmonar mide 24mm. La relación ventrículo derecho/ventrículo izquierdo es menor a 1. Corazón de tamaño conservado. Árbol tráqueo-bronquial principal permeable. Pulmones bien insuflados, sin sombras de condensación ni nódulos. No se observa derrame pleural. No se observa linfonodos mediastínicos aumentados de tamaño.

Impresión:
Válvula aortica funcionalmente bicúspide por fusión calcificada de los velos izquierdo y no coronario, no se demostró dilatación de aorta ascendente actual.